Informe de TC de tórax
Hallazgos: Examen técnicamente adecuado, con buena opacificación de la arteria pulmonar y sus ramas. No se observa defectos de llene en el árbol arterial pulmonar compatibles con trombos de tipo agudo ni crónico. El tronco de la arteria pulmonar mide 23mm. Cámaras cardiacas de tamaño conservado, con relación VD/VI < 1. Grandes vasos mediastínicos de trayecto y calibre conservados. Árbol traqueobronquial principal permeable. Pulmones adecuadamente insuflados, no se observa foco de condensación ni derrame pleural. No se observa nódulos pulmonares sospechosos. Superficie pleural y pericárdica sin alteraciones. No se observa linfonodos mediastínicos aumentados de tamaño. No se observan lesiones óseas de aspecto traumático ni sustitutivo.
Impresión diagnóstica: Examen sin evidencias de tromboembolismo pulmonar.